Descripción de hallazgos: Árbol traqueo-bronquial principal permeable. No se observa imágenes de condensación. Pequeños nódulos de hasta 3 mm, la mayoría calcificados, bilaterales, de aspecto benigno. No se observa nódulos sospechosos. Superficies pleurales y pericardio sin alteraciones. No se observa derrame pleural. Corazón de tamaño normal. Grandes vasos mediastínicos de trayecto y calibre normales. No se observa linfonodos mediastínicos mayores de 10 mm en su diámetro menor. No se observa adenopatías axilares. Esqueleto torácico sin lesiones.
Impresión: Examen sin evidencia de diseminación torácica de su patología de base.